INFORME DE TC DE TÓRAX
HALLAZGOS: Vía aérea principal permeable. No se observa focos de condensación ni nódulos pulmonares. Leve derrame pleural derecho. Grandes vasos mediastínicos permeables y de calibre conservado. Reservorio de quimioterapia en hemitórax derecho con extremo distal insinuado en aurícula derecha. Corazón de tamaño normal. Mínima cantidad líquido pericárdico. No se observan adenopatías. Sin lesiones óseas de carácter agresivo.
IMPRESIÓN: Leve derrame pleural derecho.